Informe de TC de tórax
Descripción de hallazgos: Traquea y bronquios principales permeables y de calibre normal. Leve neumotórax derecho menor del 5% del volumen pulmonar y leve derrame pleural a este mismo lado. Condensación y disminución de volumen de segmentos posteriores del lóbulo inferior derecho. Condensación subpleural en el segmento posterior del lóbulo superior derecho y lóbulo inferior izquierdo. Grandes vasos de configuración y calibre conservado. Corazón de tamaño normal. No se observan linfonodos hiliares o mediastínicos mayores de 10 mm. Ateromatosis aórtica. Nódulo suprarenal derecho de 3,3 cm. de diámetro, de estructura heterogénea y una densidad de hasta 30 UH. Múltiples fracturas costales derechas que comprometen tanto los arcos posteriores como las regiones laterales.
Impresión: Leve neumotórax y derrame pleural derecho. Condensación de aspecto atelectásico de ambos pulmones, mayor a derecha. Fracturas costales derechas múltiples. Nódulo suprarrenal derecho inespecífico, que se sugiere estudiar con medio de contraste endovenoso.